Hallazgos: Divertículo traqueal posterior. Parénquima: Bronquiectasias centrales bilaterales en los lóbulos superiores y lóbulo medio morfología arrosariadas. Aumento de atenuación en vidrio esmerilado y opacidades lineales intralobulillares peribronquiales. Banda atelectásica gruesa y algunas opacidades nodulares parcialmente definidas y con vidrio esmerilado adyacente de predominio en el pulmón derecho. Opacidades en vidrio esmerilado de distribución parcheada más evidentes en las regiones superiores Pleura: Normal. Grandes vasos mediastínicos de trayecto de calibre conservados. Calcificaciones parietales del arco, segmento torácico y abdominal de la aorta y de vasos supraaórticos. Corazón de tamaño normal. Pericardio sin alteraciones. Ateromatosis coronaria. No se identifican linfonodos mediastínicos mayores 10 mm. Esófago normal. Esqueleto torácico: Cambios degenerativos de columna dorsal. Abdomen: cálculo vesicular calcificado de 31 mm. Partes blandas de la pared: Sin hallazgos. Abdomen: Colelitiasis.
Impresión diagnóstica: Enfermedad pulmonar intersticial fibrosante con patrón broncocéntrico, no consistente con neumonía intersticial usual. Nódulos pulmonares que impresionan en contexto inflamatorio. Ateromatosis aortocoronaria. Colecistolitiasis.